Hallazgos: Árbol tráqueo-bronquial principal permeable. Grandes vasos mediastínicos de trayecto y calibre normal. Placas de ateroma en la pared aórtica. Pulmones bien insuflados, sin sombras de condensación. Nódulo de 4 mm en el segmento apicoposterior del LSI. Dos nódulos de 4 y 5 mm en la língula. No se observa derrame pleural. No se observa linfonodos mediastínicos aumentados de tamaño. Corazón de tamaño normal.
Impresión diagnóstica: Pequeños nódulos pulmonares izquierdos de naturaleza indeterminada.